TC de tórax

Hallazgos:
Examen técnicamente adecuado, con buena opacificación de la arteria pulmonar y sus ramas. No se observan defectos de llenado en el árbol arterial pulmonar compatibles con trombos. Tronco de la arteria pulmonar de 26 mm de diámetro. Cámaras cardiacas de tamaño conservado, con relación VD/VI < 1. Ateromatosis aórtica. No se observan linfonodos mediastínicos aumentados de tamaño. Derrame pleural bilateral moderado, mayor a izquierda, sin signos de loculación. Pericardio sin alteraciones. Árbol traqueo-bronquial principal permeable. Atelectasias parciales de lóbulos inferiores. Lóbulo superior izquierdo levemente disminuido de volumen, con algunas opacidades irregulares y dilataciones bronquiolares, compatibles con cambios actínicos. No se identifican imágenes de condensación ni nódulos. Esqueleto torácico sin lesiones traumáticas ni destructivas. Mastectomía izquierda. Reservorio de quimioterapia en región pectoral derecha, con extremo distal en vena cava superior. Lóbulo tiroideo izquierdo pequeño, el lóbulo tiroideo derecho aumentado de tamaño, con pequeños nódulos.

Impresión diagnóstica:
Examen sin evidencias de tromboembolismo pulmonar. Derrame pleural bilateral, mayor a izquierda, sin signos de loculación. Ateromatosis aórtica.